INFORME DE TC DE TÓRAX

HALLAZGOS:
Arbol traqueo bronquial principal permeable. Pequeñas bronquiectasias cilíndricas en el lóbulo medio, língula. Abundantes opacidades en “árbol en brote” de distribución centrolobulillar en ambos lóbulos superiores, lóbulo medio y língula y en menor medida lóbulos inferiores. Focos de relleno alveolar periférico segmento basal lateral del lóbulo inferior derecho y basal anterior del lóbulo inferior izquierdo y otros de menor tamaño en segmento medial de lóbulo medio e inferior de la língula. En el mediastino se ve numerosos linfonodos de calibre inferior a los 10 mm de ubicación subcarinal y aortopulmonar. Stent en arteria coronaria descendente anterior. Corazón de tamaño normal. Pericardio fino. No se observa derrame pleural ni pericárdico.

IMPRESIÓN:
Los hallazgos descritos a nivel pulmonar plantean como primera posibilidad bronquiolitis infecciosa, asociada a focos neumonicos.